TC DE TÓRAX
DESCRIPCIÓN DE HALLAZGOS: Examen técnicamente adecuado, con buena opacificación de la arteria pulmonar y sus ramas. Pequeños defectos de llene para una rama segmentaria apicoposterior del lóbulo superior izquierdo, sin determinar dilatación vascular categórica. Tronco de la arteria pulmonar de 24 mm de diámetro. Cámaras cardiacas de tamaño conservado, con relación VD/VI < 1. Calcificaciones coronarias. No se identifica derrame pericárdico. Grandes vasos mediastínicos de calibre y trayecto habituales. Ateromatosis parcialmente calcificada aórtica y de vasos supraaórticos. No se observan linfonodos mediastínicos aumentados de tamaño. Leve derrame pleural bilateral mayor a derecha. Árbol traqueo-bronquial principal permeable. Pulmones sin imágenes de condensación ni nódulos sospechosos. Atelectasia parcial del lóbulo inferior derecho. Banda atelectásica basal izquierda. Cambios degenerativos en la columna dorsal a nivel multisegmentario.
IMPRESIÓN: Tromboembolismo pulmonar de rama segmentaria del lóbulo superior izquierdo, sin signos de sobrecarga ventricular derecha. Leve derrame pleural bilateral mayor a derecha. Atelectasia parcial del lóbulo inferior derecho. Ateromatosis aórtica y coronaria.